Hallazgos:
Árbol traqueo-bronquial principal permeable, de calibre normal. Pulmones sin imágenes de condensación. Tenue opacidad en vidrio esmerilado en la periferia de los lóbulos inferiores, mayor a derecha. No se observa nódulos sospechosos. Opacidad focal plana en el segmento basal posterior del lóbulo inferior derecho, de aspecto hipoventilatorio. Superficies pleurales y pericardio sin alteraciones. Corazón de tamaño normal. Grandes vasos mediastínicos de calibre y trayecto normales. Calcificaciones en las paredes de la aorta, coronarias y vasos supraaórticos. No se identifica dilatación de arterias bronquiales. No se observa linfonodos mayores de 10 mm. Leve espondilosis de la columna dorsal. Leve disminución de la altura del muro anterior del cuerpo vertebral D9, sin alteraciones del muro posterior. No se observa lesiones infiltrativas. Algunas calcificaciones mamarias bilaterales. Pequeños nódulos hipodensos tiroideos bilaterales.

Impresión:
Opacidades en vidrio esmerilado bilaterales, inespecíficas, pudieran ser de origen inflamatorio o, dado el antecedente de hemoptisis, corresponder a hemorragia alveolar. Ateromatosis cálcica aortocoronaria y de los vasos supraaórticos.